Informe de TC de tórax
Hallazgos: Tráquea y bronquios centrales permeables, sin lesiones endoluminales. Compromiso pulmonar difuso caracterizado por panalización extensa de predominio periférico y en los lóbulos inferiores, no hay compromiso peribroncovascular, ni predominio de opacidades en vidrio esmerilado. No se observa nódulos pulmonares. Abundantes adenopatías mediastínicas prevasculares, paratraqueales superiores e inferiores y aorta pulmonar. Adenopatías subcarinales. Esófago torácico dilatado y con nivel hidroaéreo. Hernia hiatal por deslizamiento. Corazón de tamaño normal. El tronco de la arteria pulmonar con un calibre de 29 mm. No hay derrames pleural ni pericárdico.
Impresión diagnóstica: Enfermedad pulmonar difusa de patrón consistente con UIP. Dilatación esofágica sugerente de un trastorno motor. Adenopatías mediastínicas en este contexto. Hernia hiatal.